Informe de TC de tórax
Hallazgos: Tráquea y bronquios permeables y de calibre normal. En el segmento lateral del lóbulo inferior derecho se observa un nódulo de 3 mm. No se observan focos de condensación. Superficies pleurales normales. Corazón de tamaño normal. Aorta ascendente, mide 33 mm y la descendente 25 mm. El tronco de la arteria pulmonar principal mide 24 mm. Corazón de tamaño normal. Linfonodos mediastínicos normales. Adenopatía cervical derecha de 12 mm. Adenopatías axilares bilaterales, la mayor de ellas ubicada en la axila izquierda de 25 mm.
Impresión diagnóstica: Pequeño nódulo pulmonar derecho de naturaleza indeterminada. Adenopatías axilares bilaterales y adenopatía cervical derecha.